Informe de TC de tórax

Hallazgos:
Tubo endotraqueal con extremo a aproximadamente 4 cm de la carina. Persiste engrosamiento parietal de la tráquea, bronquios principales y segmentarios, comprometiendo sus paredes anterolaterales, con respeto de la pared posterior, de similar cuantía que en examen previo. Sus lúmenes permanecen permeables, sin cambios significativos. No se observa imágenes de condensación. Atelectasias subsegmentarias en lóbulos inferiores. Numerosos nódulos pulmonares calcificados en el lóbulo inferior izquierdo, asociado a zonas hiperlúcidas posiblemente por atropamiento aéreo. Imágenes quísticas de hasta 10 mm en el lóbulo inferior izquierdo, sin cambios. No se observa derrame pleural ni neumotórax. Grandes vasos mediastínicos de calibre normal. Corazón de tamaño normal. Linfonodos mediastínicos de tamaño normal. Sonda enteral con extremo infradiafragmático.

Impresión:
Engrosamiento parietal de tráquea, bronquios principales y segmentarios de similar cuantía que en examen previo, concordante con diagnóstico de referencia. Resto del examen sin cambios significativos.